TC de tórax
Hallazgos: Árbol traqueo bronquial principal permeable. Secreciones en el bronquio fuente derecho. Bronquiectasias varicosas y quísticas en el lóbulo medio, el cual se encuentra completamente atelectásico. Otras bronquiectasias cilíndricas aisladas en los segmentos anterior del lóbulo superior derecho y basal anteromedial del lóbulo inferior izquierdo. No se observa focos de condensación ni nódulos mayores a 4 mm. No se observa derrame pleural. Corazón de tamaño normal. Pericardio sin alteraciones. Grandes vasos mediastínicos de trayecto y calibre conservado. No se observa linfonodos mediastínicos aumentados de tamaño. Esqueleto torácico sin evidencias de lesiones óseas traumáticas ni destructivas. Hernia hiatal por deslizamiento, con ascenso del fondo gástrico el tórax.
Impresión: Bronquiectasias y atelectasia completa del lóbulo medio. Hernia hiatal.